Descripción de hallazgos: Árbol tráqueo-bronquial principal permeable. Pequeña área de vidrio esmerilado en el segmento lateral del lóbulo medio. Atelectasias lineales en ambas bases pulmonares con predominio a izquierda. Derrame pleural bilateral de mayor cuantía a derecha, con burbujas aéreas en su interior. En forma bilateral se dispone en las regiones posteriores, presenta lóculo en la cisura mayor a derecha y engrosamiento de la pleural parietal bilateral. Pequeño neumotórax apical izquierdo. Corazón de tamaño normal. Grandes vasos mediastínicos de calibre y trayecto conservado. El tronco de la arteria pulmonar mide 28 mm de diámetro. La aorta ascendente mide 27 mm y la descendente 22 mm, respectivamente. Catéter venoso central ingresando por vena subclavia derecha, con extremo distal en vena cava superior. Linfonodos mediastínicos y de las cadenas mamarias levemente aumentados de tamaño. Esqueleto torácico sin alteraciones. Moderada cantidad de enfisema de las partes blandas del hemitórax izquierdo. Nódulo tiroideo izquierdo de 7 mm.
Impresión: Derrame pleural bilateral moderado mayor a derecha. Neumotórax marginal apical izquierdo. Atelectasias bibasales. Enfisema subcutáneo izquierdo.